Hallazgos: Árbol traqueo-bronquial principal permeable. Disminución de volumen del lóbulo inferior derecho y lóbulo medio. Aumento del tejido adiposo extrapleural en la base derecha. Área de atenuación en vidrio esmerilado en los segmentos basales del LID y parte del lóbulo medio, asociado a engrosamiento bronquial, bandas atelectásicas, algunas áreas de condensación, con presencia de broncograma aéreo y leve derrame pleural derecho. Pequeños nódulos pulmonares de 2 mm (Imágenes 21 y 47) en el segmento anterior del LSI. Adicionalmente se observan algunos nódulos calcificados en el segmento basal lateral del LID de 8 mm, en el espesor del foco de condensación. No se observan masas ni nódulos sospechosos mayores de 3 mm. Corazón de tamaño normal. Pericardio sin alteraciones. Grandes vasos mediastínicos permeables. Ateromatosis aórtica. No se observan adenopatías mediastínicas aumentados de tamaño. Algunos linfonodos con calcificaciones periféricas, mediastínicos e hiliares. Pequeña hernia diafragmática posterior izquierda con contenido adiposo. Esqueleto torácico con cambios degenerativos multisegmentarios, sin evidencia de lesiones traumáticas ni destructivas.
Impresión diagnóstica: Foco de condensación, en vidrio esmerilado y atelectasia en el LID y lóbulo medio, que impresiona corresponder a la evolución de una neumonía en vías de resolución. No se observan hallazgos sugerentes de una lesión neoplásica. Leve derrame pleural derecho. Ateromatosis aórtica.